Tomografía computada de tórax

Hallazgos:
Traquea y bronquios principales permeables. En el aspecto póstero-lateral derecho de la traquea se identifican dos pequeños traqueoceles. No se identifican imágenes de condensación pulmonar ni nódulos de aspecto sospechoso. Tenues cambios cicatriciales apicales bilaterales. Fenómenos atelectásicos en el lóbulo inferior izquierdo. Grandes vasos mediastínicos de calibre y trayecto conservados. No se identifican linfonodos hiliares ni mediastínicos aumentados de tamaño. No presentan cambios al comparar con estudio previo. Corazón de tamaño normal. Pericardio sin alteraciones. No se observa derrame pleural ni neumotórax. No se observan linfonodos axilares prominentes descritos previamente. Esqueleto óseo torácico sin lesiones óseas traumáticas ni destructivas.

Impresión:
Examen sin hallazgos sugerentes de diseminación secundaria en el tórax.